INFORME DE TC DE TÓRAX
DESCRIPCIÓN DE HALLAZGOS: Examen técnicamente adecuado, con buena opacificación de la arteria pulmonar y sus ramas. No se observa defectos de llene sugerentes de trombos. Tronco de la arteria pulmonar mide 22 mm. Grandes vasos mediastínicos de trayecto y calibre normal, con placas de ateroma parcialmente cálcicas en arco aórtico y origen de subclavia izquierda. Cámaras cardíacas de tamaño normal. No se observa derrame pericárdico. Adenopatías hiliares de hasta 9 mm y paratraqueal inferior derecha, subaórtica y subcarinales de hasta 12 mm. Pequeña hernia hiatal. Superficies pleurales sin alteraciones. Vía aérea central permeable. Similar extensión y leve mayor densidad de las opacidades periféricas en vidrio esmerilado. Los focos de condensación mantienen su distribución periférica en banda con focos de respeto subpleural, que se asocia a leves dilataciones bronquiolares. Moderado enfisema pulmonar sin cambios. No se observa lesiones óseas de aspecto agresivo.
IMPRESIÓN: Sin evidencia de tromboembolismo pulmonar. Similar extensión del compromiso parenquimatoso pulmonar, con persistencia de condensaciones periféricas en banda con algunas características imagenológicas descritas en neumonía organizada. Moderado enfisema pulmonar, estable. Adenopatías hiliares y mediastínicas, de aspecto reactivo. Ateromatosis aórtica y de trocos supraaórticos. Resto sin cambios.